Hallazgos:
Atelectasia lobar inferior izquierda por lesión expansiva que amputa completamente este bronquio y comprime parcialmente el bronquio del lóbulo superior desde su pared posterior. Nódulo sólido de 5 mm en el segmento superior del lobulo superior derecho. Nódulo sólido de 2 mm en el segmento anterior del lobulo superior derecho. Nódulo de 4,6 mm en el segmento lateral del lobulo medio. Adenopatía subcarinal de aproximadamente 3,5 cm. de diámetro. En el cuerpo de la 3° vértebra dorsal se observa una lesión lítica de 14 mm. de diámetro. Estructuras vasculares mediastinicas sin alteraciones. Camaras cardíacas de tamaño normal. IR

Impresión diagnóstica:
medio de contraste para precisar sus límites. Nódulos pulmonares de naturaleza indeterminada en los segmentos mencionados. Adenopatía mediastínica subcarinal. Lesión lítica vertebral.